Informe de TC de tórax
Hallazgos: Examen técnicamente adecuado, con buena opacificación de la arteria pulmonar y sus ramas. No se observan defectos de lleno en el árbol arterial pulmonar que sugieran trombos. El tronco de la arteria pulmonar mide 24 mm de diámetro. Corazón de tamaño normal, con cámaras cardíacas conservados, cuya relación VD/VI es menor a 1. No se observa engrosamiento pericárdico. Mínimo derrame pericárdico. Grandes vasos mediastínicos de calibre y trayecto normales. No se observan adenopatías hiliares ni mediastínicas. No se observa engrosamiento ni derrame pleural. Árbol traqueobronquial izquierda permeable. No se observan focos de condensación. Finas atelectasias subsegmentarias bibasales. No se observan nódulos mayores de 5 mm. Esqueleto torácico sin evidencia de lesiones óseas traumáticas ni destructivas. En los cortes complementarios de abdomen se identifica una gran masa hipovascular de la cabeza y cuerpo pancreático de aproximadamente 70 mm de diámetro mayor, con centro hipodenso, en íntimo contacto con la curvatura menor del estómago, que determina dilatación de la vía biliar extra hepática de hasta 18 mm, dilatación del conducto de Wirsung y atrofia de la cola pancreática. Contacta la confluencia esplenomesentérica, sin claros signos de invasión del tronco celíaco ni de la nivel arteria mesentérica superior. Tenue aumento de la densidad del tejido adiposo contiguo a la cabeza pancreática.
Impresión: Examen sin evidencias de tromboembolismo pulmonar. Masa hipovascular de la cabeza y cuerpo de páncreas compatible con adenocarcinoma, con probable compromiso de la confluencia espleno mesentérica y dilatación de la vía biliar.